Tomografía computada de tórax

Descripción de hallazgos:
Se logra adecuada representación de tronco de la arteria pulmonar y ramas hasta el nivel subsegmentario. Se observa defecto de llene a nivel de arterias subsegmentarias para los segmentos basal posterior y basal lateral del lóbulo inferior derecho, compatible con trombosis. El tronco de la arteria pulmonar es de calibre conservado, mide 21 mm de diámetro. La relación entre ventrículo derecho y ventrículo izquierdo es menor a 1. A nivel del parénquima pulmonar se observan algunas bandas atelectásicas bibasales y fenómenos hipoventilatorios en ambos lóbulos inferiores. No hay signos de infartos pulmonares. Arbol traqueo bronquial principal permeable. Corazón de tamaño conservado. Aorta torácica permeable, de calibre conservado. No se observan linfonodos mediastínicos aumentados de tamaño. No hay signos de derrame pleural ni neumotórax. Incidentalmente, se observa un nódulo tiroídeo izquierdo de 8 mm de diámetro.

Impresión:
Signos de tromboembolismo pulmonar para arterias subsegmentarias para los segmentos basal posterior y basal lateral del lóbulo inferior derecho.